Informe de TC de tórax

Hallazgos:
Tubo traqueal bien posicionado. Bronquios principales permeables. Pulmones regularmente insuflados. Condensaciones atelectásicas de segmentos basales de los lóbulos inferiores. Vía venosa central derecha con extremo distal en vena cava superior. No observo derrame pleural ni neumotórax. Sonda enteral por esófago torácico con extremo distal dirigido al abdomen. Respecto a control previo disponible (tomografía computada del 3 de marzo) no observo diferencias significativas.